Hallazgos:
Vía aérea principal permeable. No se identifican imágenes de condensación ni nódulos sospechosos. Pequeño nódulo calcificado en segmento basal lateral del lóbulo inferior derecho y pequeño linfonodo subpleural izquierdo, benignos. Superficies pleurales y pericardio sin alteraciones. Corazón de tamaño normal. Grandes vasos mediastínicos de calibre y trayecto normales. No se identifica linfonodos mediastínicos aumentado tamaño. Esqueleto torácico sin lesiones óseas traumáticas ni destructivas evidentes. Espondilosis dorsal multisegmentaria. Nódulo tiroideo izquierdo de 9 mm.

Impresión:
Nódulo tiroideo izquierdo.